TC DE TÓRAX

HALLAZGOS:
Vía aérea principal permeable. No se observa focos de condensación ni nódulos de carácter sospechoso. Varios nódulos y micronódulos pulmonares agrupados, en relación a los ejes broncovasculares, comprometen los segmentos posteriores de los lóbulos superiores, los segmentos superiores de los lóbulos inferiores y, en menor medida, los segmentos basales anteriores de los lóbulos inferiores y las cisuras. Nódulo subpleural calcificado de 3 mm en el segmento apicoposterior del lóbulo superior izquierdo. Foco de vidrio esmerilado en la región medial del lóbulo inferior derecho en relación a osteofitos de la columna dorsal. No se observa derrame pleural. Grandes vasos mediastínicos de calibre normal. Calcificaciones parietales aórticas. Corazón de tamaño normal, sin derrame pericárdico. Algunas calcificaciones en arterias coronarias. No se observa adenopatías. Los linfonodos mediastínicos presentan en su mayoría tenues calcificaciones. Glándula tiroides con nódulos hipodensos bilaterales. Esqueleto torácico sin lesiones infiltrativas o traumáticas.

IMPRESIÓN:
Patrón micronodular pulmonar bilateral con distribución perilinfática, que dado los antecedentes, sugiere neumoconiosis (silicosis). Ateromatosis aortocoronaria. Nódulos tiroideos.